Tomografía computada de tórax
Descripción de hallazgos: Árbol traqueo-bronquial principal permeable. Atelectasias lineales bibasales subsegmentarias y también el ápice del LSI No se observan focos de condensación. Nódulo de 3 mm (imagen 63) en el segmento apicoposterior del LSI. Superficies pleurales y pericardio sin alteraciones. Corazón de tamaño normal. Grandes vasos mediastínicos de trayecto y calibre normales. No se observan linfonodos mediastínicos aumentados de tamaño. Esqueleto torácico sin lesiones traumáticas ni infiltrativas evidentes.
Impresión: Nódulo de 3 mm en el LSI, de aspecto indeterminado. Atelectasias bibasales y apicales del LSI.